Tomografía computada de tórax
Hallazgos: Árbol traqueo bronquial principal permeable. No se observan focos de condensación. Área focal de enfisema en el lóbulo superior derecho. Nódulo pulmonar sólido en el segmento ápico-posterior del lóbulo superior izquierdo de 5 mm, sin cambios (imagen 21). Nódulo sólido subpleural en el segmento basal lateral del lóbulo inferior izquierdo de 4 mm, sin variación (imagen 106). Nódulo sólido subpleural en el segmento basal posterior del lóbulo inferior derecho de 4 mm, sin cambios (imagen 106). Otros pequeños nódulos pulmonares menores a 3 mm. No se observa engrosamiento ni derrame pleural. Grandes vasos mediastínicos de trayecto habitual. Tronco de la arteria pulmonar levemente dilatado, mide 30 mm de diámetro. El resto de los vasos mediastínicos presentan calibre habitual. Corazón de tamaño normal. No se observa derrame pericárdico. Linfonodo paratraqueal inferior derecho de 9 mm, con preservación del hilio graso. Linfonodo latero aórtico derecho de hasta 10 mm, también con preservación del hilio graso. No observo otros linfonodos hiliares o mediastínicos aumentados de tamaño. Esqueleto torácico sin lesiones óseas traumáticas o destructivas. Signos de patología degenerativa torácica lumbar de predominio en dorsal. Nódulo hipodenso tiroideo izquierdo de hasta 7 mm.
Impresión diagnóstica: Nódulos pulmonares sólidos bilaterales de naturaleza indeterminada, sin cambios respecto a examen previo. Leve dilatación de la arteria pulmonar.. Nódulo tiroideo izquierdo.